Tomografía computada de tórax
Hallazgos: Tráquea y bronquios de calibre normal, permeables. Nodulillos centrolobulillares mal definidos, la mayoría con morfología de "árbol en brote", que comprometen los segmentos basales del lóbulo inferior derecho, medial del lóbulo medio y posterior del lóbulo superior derecho. Pequeños focos de relleno alveolar peribronquiolares en el segmento medial del lóbulo medio, basal medial del lóbulo inferior derecho y basales posterior y anteromedial del lóbulo inferior izquierdo. Banda atelectásica en lóbulo inferior derecho. Leve enfisema pulmonar de predominio centrolobulillar. Algunas imágenes nodulares centrolobulillares mal definidas en vidrio esmerilado con centro cavitado que no mayores de 5 mm en los lóbulos superiores. Superficies pleurales lisas, sin derrame. Corazón de tamaño normal. Calcificaciones coronarias. Arteria pulmonar de calibre normal. Aorta de calibre y trayecto normales, con placas de ateroma calcificadas en las paredes. No se identifica adenopatías mediastínicas ni axilares. Pequeños linfonodos hiliares bilaterales. No se identifica lesiones óseas destructivas. Cambios degenerativos de la columna dorsal.
Impresión: Examen sin evidencias de compromiso metastásico por su enfermedad de base. Pequeños focos de relleno alveolar en lóbulo medio y lóbulos inferiores y signos de bronquiolitis infecciosa derecha. Nódulos centrolobulillares cavitados en los lóbulos superiores, pudieran estar en relación con hábito tabáquico (histiocitosis de células de Langerhans). Ateromatosis aortocoronaria.